Informe de TC de tórax
Hallazgos: Tráquea y bronquios principales permeables. No se observa imágenes de condensación ni nódulos pulmonares sospechosos. Superficies pleurales y pericardio sin alteraciones. Corazón de tamaño normal. Grandes vasos mediastínicos de calibre y trayecto conservado. No se identifican linfonodos mediastínicos aumentado de tamaño. No se observa lesiones óseas infiltrativas ni destructivas torácica. Desviación escoliótica de la columna dorsal. Quiste hepático izquierdo de 40 mm. Quiste renal izquierdo de aspecto simple.
Impresión: Control cáncer de tiroides sin signos de diseminación torácica.